Informe de TC de tórax
Hallazgos: Vía aérea central permeable, con algunas secreciones traqueales. Imagen de impactación mucosa en bronquio subsegmentario apical derecho. No se identifican imágenes de condensación. Algunos bandas pleuroparenquimatosas biapicales mayores a derecha, de aspecto cicatricial. Nódulo sólido de 5 mm en el lóbulo inferior izquierdo (imagen 143). No se observa derrame pleural ni pericárdico. Pequeños defectos diafragmáticos basales posteriores bilaterales, sin signos de complicación. Corazón de tamaño normal. Algunas calcificaciones en vasos coronarios. Grandes vasos mediastínicos de trayecto y calibre normales. Leves calcificaciones en arco aórtico y troncos supraaórticos, y en segmentos visibles de la aorta abdominal. No se identifican adenopatías mediastínicas. Esqueleto torácico sin lesiones óseas traumáticas ni destructivas. Nódulo tiroideo izquierdo parcialmente calcificado de 7 mm. Pequeña hernia hiatal por deslizamiento.
Impresión: Examen sin signos de enfermedad pulmonar intersticial difusa. Imágenes de impactación mucosa del lóbulo superior derecho. Nódulo pulmonar en el lóbulo inferior izquierdo, inespecífico. Ateromatosis aortocoronaria y de vasos supraaórticos Pequeña hernia hiatal. Nódulo tiroideo izquierdo parcialmente calcificado.